Tomografía computada de tórax
Descripción de hallazgos: Examen técnicamente adecuado, con buena opacificación de la arteria pulmonar y sus ramas. No se observan defectos de llene en el árbol arterial pulmonar compatibles con trombos. Tronco de la arteria pulmonar de 28 mm de diámetro. Cámaras cardiacas de tamaño conservado, con relación VD/VI < 1. Grandes vasos mediastínicos sin alteraciones. Calcificaciones parietales de las arterias coronarias y de la aorta. Linfonodos paratraqueales, de la ventana aorto pulmonar, subcarinales e hiliares derechos aumentados de tamaño. Derrame pericárdico de discreta cuantía. No se observa derrame pleural. Árbol traqueo-bronquial principal permeable. Bonquiectasias por tracción bilaterales de predominio basal y posterior. Además se aprecian opacidades reticulares y septos engrosados bilaterales. Foco de condensación del segmento superior del lóbulo inferior derecho. Múltiples focos de densidades en vidrio esmerilado bilaterales. Esqueleto torácico sin lesiones.
Impresión diagnóstica: Examen sin evidencias de tromboembolismo pulmonar. Enfermedad pulmonar difusa con elementos de fibrosis, actualmente con densidades en vidrio esmerilado y condensación, lo que podría estar en contexto de una agudización de su enfermedad de base, o bien de una sobreinfección. Se sugiere control una vez que se haya solucionado el problema agudo. Adenopatías mediastínicas, posiblemente en contexto de su enfermedad pulmonar de base. Ateromatosis aórtica y de las arterias coronarias.